Tomografía computada de tórax
Descripción de hallazgos: Las extensas condensaciones del lobulo superior izquierdo y lobulo inferior derecho han desaparecido. La colección extrapleural apical derecha que en examen previo se observaba comunicada a la lesion de la traquea ha desaparecio. La tráquea muestra dos defectos en la región posterior conectadas a pequeñas colecciones de gas en mediastino posterior. Extenso derrame pleural izquierdo sin variaciones. Condensación y atelectasia del lobulo inferior izquierdo, sin variaciones. No es posible precisar si esto corresponde a neumonia o fenómenos de atelectasia pasiva. Tubo de drenaje cervical izquierdo. Cateter venoso central derecho con extremo distal en vena cava superior. Tubo endotraqueal con su extremo distal a 14 mm de la carina. Dos tubos de drenaje pleural derecho Enfisema subcutaneo. Ostoetomía del segmento distal de la clavícula izquierda y esternón . Corazón y grandes vasos sin alteración. Neumopericardio y neumotórax derecho leve. Leve derrame pleural derecho. No se observa el estómago ascendido.
Impresión: Notable mejoría de los focos de condensación pulmonar previos y de la colección extrapleural apical derecha comunicada a la lesion traqueal. Derrame pleural izquierdo y condensacion lobar del lobulo inferior izquierdo sin variaciones.